Tomografía computada de tórax
Hallazgos: Vía aérea principal permeable. No se observa focos de condensación. Cambios de aspecto post actínico en lóbulos superiores, mayor a derecha y en el lóbulo medio. Ha aparecido una opacidad nodular en vidrio esmerilado en el segmento basal lateral del lóbulo inferior izquierdo de 8 mm (imagen 122). No se observa derrame pleural. Aorta torácica permeable de calibre normal, con placas de ateroma parcialmente calcificadas parietales, así como en los troncos supraaórticos. Tronco arterial pulmonar de calibre normal. No se observa trombos en sus ramas principales. Corazón de tamaño normal. Calcificaciones en arterias coronarias. No se observa derrame pericárdico. La vena yugular interna izquierda es más pequeña que su contralateral. No se obtiene representación de la vena subclavia izquierda. La vena braquiocefálica izquierda y las venas principales derechas se encuentran permeables. Linfonodos mediastínicos de tamaño normal. No se observa adenopatías hiliares ni axilares. Signos de mastectomía derecha y cambios de aspecto postratamiento en mama izquierda. Esqueleto torácico sin lesiones infiltrativas. Imágenes quísticas hepáticas izquierdas.
Impresión: Opacidad nodular en vidrio esmerilado del lóbulo inferior izquierdo de naturaleza indeterminada. Se sugiere controlar en 3 meses. Signos de trombosis venosa crónica subclavia izquierda. Resto del estudio sin variaciones significativas.